Tomografía computada de tórax
Hallazgos: Árbol traqueo-bronquial principal permeable. Leve engrosamiento difuso de las paredes bronquiales. Parénquima pulmonar sin imágenes de condensación ni nódulos sospechosos. Superficie pleural y pericardio sin alteraciones. Corazón de tamaño normal. Grandes vasos mediastínicos de trayecto y calibre conservados. No se identifican adenopatías mediastínicas según criterio de tamaño. No se observan lesiones óseas traumáticas ni destructivas.
Impresión: Leve engrosamiento inespecífico de las paredes bronquiales.